Hallazgos: Árbol tráqueo-bronquial principal permeable. No se observa focos de condensación. Nódulo pulmonar sólido de 10 mm en segmento superior del lóbulo inferior derecho, redondeado, bien definido, que tras la administración de medio de contraste muestra realce menor a 15 UH hasta los 4 min. post-inyección. Caudal a el se observa dos pequeños nódulos satélites de 3 mm de diámetro. No se observa derrame pleural ni neumotórax. Grandes vasos mediastínicos de trayecto y calibre normales, con algunas placas de ateroma calcificadas parietales aórticas. Corazón de tamaño normal. Linfonodos cervicales inferiores izquierdos de hasta 13 mm. Linfonodos paratraqueales superiores derechos de hasta 7 mm. Signos de daño hepático crónico e hipertensión portal.
Impresión diagnóstica: Nódulo pulmonar sólido derecho de naturaleza indeterminada. Su comportamiento con uso de contraste EV es sugerente de benignidad. Linfonodos cervicales inferiores izquierdos y mediastínicos levemente aumentados de tamaño. Ateromatosis cálcica aórtica.